Tomografía computada de tórax
Hallazgos: Árbol traqueo bronquial principal permeable. Tubo traqueal con extremo distal de 35 mm de la carina. No se observa imágenes de condensación. Densidades lineales en segmento anterior y língula del lóbulo superior izquierdo, de aspecto cicatricial. Bandas atelectásicas bibasales. Imagen quística basal posterior derecha de 15 mm, inespecífica. Nódulo de 3 mm en segmento apical del lóbulo superior derecho (imagen 97). Superficies pleurales sin alteraciones. Leve derrame pericárdico. Corazón de tamaño normal. Ateromatosis cálcica de arterias coronarias. Dilatación del tronco de la arteria pulmonar, mide 36 mm. Resto de grandes vasos mediastínicos de trayecto y calibre normal. Ateromatosis cálcica de la raíz aórtica, arco aórtico y aorta descendente. Catéter venoso subclavio derecho con extremo distal en vena cava superior. No se observa adenopatías mediastínicas. Esqueleto torácico sin lesiones traumáticas ni destructivas.
Impresión: Bandas atelectásicas bibasales. Nódulo pulmonar derecho, inespecífico. Dilatación del tronco de la arteria pulmonar, lo que puede estar dado por hipertensión pulmonar. Ateromatosis cálcica aortocoronaria.